TC de tórax
Hallazgos: Tráquea y bronquios principales permeables. Existen escasas tenues opacidades micronodulares en vidrio esmerilado centrolobulillares de distribución predominante en lóbulos superiores. Leve enfisema centrolobulillar y paraseptal. Los nódulos de 3 mm en el segmento anterior de lóbulo superior derecho (imagen 99 y 124), y en el lóbulo medio (imagen 154 y 163), sin cambios significativos de tamaño. Los pequeños nódulos cisurales bilaterales adosados y poligonales, con el aspecto de linfonodos intrapulmonares, no presentan cambios significativos. No han aparecido otros nódulos. Fina banda atelectásica lingular. Han desaparecido las opacidades lineales subpleurales de los lóbulos inferiores. Grandes vasos mediastínicos de trayecto y calibre normales. Corazón de tamaño normal. Calcificaciones en vasos coronarios. No se observa linfonodos mediastínicos ni axilares aumentados de tamaño. Pequeños linfonodos retrotraqueales de hasta 6 mm, inespecíficos y sin cambios. Pericardio sin alteraciones. No se observa derrame pleural. Esqueleto torácico sin lesiones infiltrativas. I
Impresión diagnóstica: Pequeños nódulos pulmonares inespecíficos, estables en tamaño. Signos de bronquitis respiratoria, posiblemente en contexto de hábito tabáquico y escaso enfisema pulmonar.